Descripción de hallazgos: Árbol traqueo-bronquial principal permeable. Atelectasia pasiva, con bronquios permeables, del LII. Foco de condensación mal delimitado, en segmentos apical y posterior del LSD, rodeado de áreas de vidrio esmerilado. Existen otros focos más pequeños de condensación peribroncovasculares en LSI, LM, y língula. Moderado enfisema de distribución centrolobulillar y paraseptal y predominio en lóbulos superiores. Cisura de la vena ácigos accesoria. Moderado derrame pleural bilateral, sin loculaciones, no se identifica realce o nódulos pleurales. Pericardio sin alteraciones. Corazón de tamaño normal. Grandes vasos mediastínicos de calibre normales. Aorta de trayecto elongado con leve cantidad de placas ateromatosas, algunas calcificadas. No se observan linfonodos mediastínicos mayores de 10 mm Tiroides aumentada de tamaño. Catéter venoso subclavio derecho con extremo distal en vena cava superior. Esqueleto torácico sin lesiones traumáticas ni infiltrativas evidentes.
Impresión: Foco de condensación del LSD, asociado a otros focos de condensación más pequeños bilaterales. Derrame pleural bilateral, asociado a atelectasia pasiva de lóbulos inferiores, mayor en LII. Moderado enfisema pulmonar. Ateromatosis aortica. Bocio.